HALLAZGOS: Árbol traqueo-bronquial principal permeable. Pulmones sin imágenes de condensación. Nódulo sólido de 5 mm en la língula (imagen 149). Atelectasia parcial del lóbulo inferior izquierdo. Leve derrame pleural izquierdo. Cámaras cardiacas de tamaño conservado, con relación VD/VI < 1. No hay pericárdico. Tronco de la arteria pulmonar de 23 mm de diámetro. Defectos de llene compatibles con trombos, para la rama arterial del lóbulo inferior izquierdo y ramas del segmento posterior del LSD, lóbulo medio y segmentos basales del LID, que determinan leve dilatación del calibre de los vasos a ese nivel. No se observa linfonodos mediastínicos aumentados de tamaño. Esqueleto torácico sin lesiones traumáticas ni infiltrativas evidentes.
IMPRESIÓN DIAGNÓSTICA: Tromboembolismo pulmonar de aspecto agudo bilateral para las ramas descritas, sin signos de sobrecarga ventricular derecha. Nódulo pulmonar de aspecto inespecífico. Leve derrame pleural izquierdo.